INFORME DE TC DE TÓRAX
HALLAZGOS: Árbol traqueobronquial principal permeable. No se observan imágenes de condensación ni nódulos sospechosos. Trazas de enfisema centrolobulillar. Pequeña calcificación lineal en segmento posterior del lóbulo superior derecho, con leve retracción cisural, de aspecto cicatricial. No se observa derrame pleural ni pericárdico. Corazón de tamaño normal. Leve dilatación de la aorta ascendente, que alcanza los 40 mm de diámetro. Restantes grandes vasos mediastínicos de calibre trayecto normales. No se observan linfonodos mediastínicos ni hiliares aumentados de tamaño. Esqueleto torácico sin lesiones de aspecto agresivo. Leve espondilosis dorsal.
IMPRESIÓN DIAGNÓSTICA: Examen sin evidencia de diseminación torácica. Leve enfisema pulmonar. Leve dilatación de la aorta ascendente. Espondilosis dorsal leve.